Informe de TC de tórax
Hallazgos: Árbol traqueobronquial principal permeable con leve engrosamiento bronquial. Bronquiolectasias en lóbulo medio y língula con impactaciones mucosas, sin cambios. No se observa focos de condensación. Los nódulos en vidrio esmerilado del segmento apical derecho (imagen 38) y segmento basal anterior del lóbulo inferior derecho (imagen 198), no presentan cambios. Ya no se observan las opacidades nodulares en vidrio esmerilado del segmento basal lateral del lóbulo inferior izquierdo. Atelectasia cicatricial parcial del segmento superior del lóbulo inferior izquierdo y cambios de aspecto secuelar actínico en la periferia de la língula. Trazas de enfisema. No se identifica derrame pleural. Grandes vasos mediastínicos permeables, escasa representación de la vena yugular interna derecha, posiblemente secuelas de trombosis. Ateromatosis de la aorta y coronarias. Corazón de tamaño normal, sin derrame pericárdico. Calcificaciones en el anillo mitral. No se observa adenopatías mediastínicas. Calcificaciones en el tejido mamario bilateral, de hasta 6 mm. Reservorio de quimioterapia en hemitórax derecho con extremo distal en vena cava superior. Esqueleto torácico sin lesiones óseas de aspecto agresivo. Nódulos hipodensos tiroideos bilaterales, de similar tamaño al del estudio previo.
Impresión diagnóstica: Pequeños nódulos pulmonares subsólidos, estables. Resolución de algunas opacidades pulmonares en vidrio esmerilado con respecto estudio previo, lo que sugiere naturaleza inflamatoria. El resto del estudio no presenta variaciones significativas.